INFORME DE TC DE TÓRAX
HALLAZGOS: Árbol traqueo-bronquial principal permeable. No se observan imágenes de condensación. Nódulo subsólido de 5 mm en el segmento lateral del lóbulo medio (imagen 166). Pequeño nódulo subpleural de 4 mm en el mismo segmento (imagen 180). No se observa derrame pleural ni pericárdico. Corazón de tamaño normal. Grandes vasos mediastínicos de calibre conservado. No se observa linfonodos mediastínicos aumentados de tamaño. Esqueleto torácico sin lesiones traumáticas ni infiltrativas
IMPRESIÓN DIAGNÓSTICA: Pequeños nódulos pulmonares del lóbulo medio, de naturaleza indeterminada.